Tomografía computada de tórax

Hallazgos:
Arbol traqueal bronquial principal permeable. Masa solida de 32 mm de diámetro en el núcleo del lóbulo inferior izquierdo, a nivel de la pirámide de los bronquios segmentarios basales. Amputa un bronquio subsegmentario basal anteromedial y contacta ampliamente con la pleural mediastínica. Numerosos nódulos sólidos en ambos campos pulmonares. Adenopatías subcarinales confluentes, de 18 mm en el eje menor. Adenopatía paratraqueal inferior izquierda de 15 mm en el eje menor, adyacente al esófago. Grandes vasos mediastínicos de trayecto normal y calibre normal. Ateromatosis cálcica en aorta, con algunas placas ulceradas. Hernia hiatal para-esofágica.

Impresión diagnóstica:
Masa pulmonar izquierda central de aspecto neoplásico, con amplio contacto con superficie pleural mediastínica. Adenopatías mediastínicas subcarinales y paratraqueales ipsilaterales. Nódulos pulmonares sólidos distribuidos en ambos campos pulmonares, compatibles con metástasis. Gran hernia hiatal esofágica.